Hallazgos:
Árbol traqueo-bronquial principal permeable. Pulmones adecuadamente insuflados. Condensaciones con broncograma aereo, no cavitadas, en ambas bases pulmonares. No se observan nódulos pulmonares mayores de 3 mm. Derrame pleural de leve cuantía bilateral, mayor a izquierda, sin evidencia de loculacion. Leve derrame pericardico. Grandes vasos mediastínicos sin alteraciones. Linfonodos mediastínicos de tamaño normal. Corazón de tamaño normal Esqueleto torácico sin lesiones.

Impresión diagnóstica:
Consensaciones bibasales asociadas a derrame plural bilateral y pericardico, de escasa cuantía.